TOMOGRAFÍA COMPUTADA DE TÓRAX

HALLAZGOS:
Vía aérea principal permeable. No se observa focos de condensación ni nódulos pulmonares sospechosos mayores de 3 mm. Escasos pequeños nódulos de hasta 3 mm en segmento apicoposterior del lóbulo superior izquierdo (imagen 101) y otros en lóbulo medio (imágenes 211 y 263), de morfología poligonal y sin cambios, que pueden corresponder a linfonodos intra pulmonares. Se han resuelto las áreas de vidrio esmerilado del lóbulo superior derecho. No se observa derrame pleural y ya no es visible el derrame pericárdico. Grandes vasos mediastínicos de calibre normal. Corazón de tamaño normal. No se identifican adenopatías mediastínicas, hiliares ni axilares. Esqueleto torácico sin lesiones de aspecto agresivo. Vía venosa central de inserción periférica subclavia derecha, con extremo distal en vena cava superior.

IMPRESIÓN:
Resolución de las opacidades en vidrio esmerilado y del derrame pericárdico. Estudio sin evidencia de diseminación torácica.